Informe de TC de tórax

Hallazgos:
Nódulo endobronquial en el segmento apical del lóbulo superior derecho. Han aparecido múltiples nódulos pulmonares sólidos bilaterales, como también algunos han aumentado de tamaño por ejemplo nódulo sólido del 10 mm en el segmento apical del lóbulo inferior derecho que en último estudio media 6mm (imagen 191, serie 1) o nódulo del lóbulo medio que medía 2 mm actualmente mide 6mm (imagen 209). Corazón de tamaño normal. No se observa derrame pericárdico. No se observa derrame pleural ni neumotórax. Grandes vasos mediastínicos de trayecto y calibre normales. Reservorio subcutáneo izquierdo, con su extremo distal en vena cava superior, sin cambios. Ha vuelto a aparecer adenopatía hiliar derecha de 12 mm, que no era visible desde estudio 12/09/2016. Adenopatía retrocrural derecha de similar tamaño respecto a estudio previo. Aumento de tamaño del timo. Varices esofágicas. Esclerosis del cuerpo vertebral de C7 que impresoina corresponder a una localización secundaria.

Impresión diagnóstica:
Control de cáncer de colon etapa IV con aumento de número y tamaño de nódulos sólidos bilaterales. Adenopatía hiliar derecha. Esclerosis cuerpo vertebral de C7 con aspecto de una lesión secundaria.